Informe de TC de tórax

Hallazgos:
Árbol traqueo-bronquial principal permeable. Pulmones sin imágenes de condensación ni nódulos mayores de 5 mm. Superficies pleurales sin alteraciones, no se observa derrame. Corazón de tamaño normal. Mínima cantidad de líquido pericárdico. Grandes vasos mediastínicos de trayecto y calibre normales. Ateromatosis cálcica aortocoronaria y de troncos supraaórticos. No se observa linfonodos mediastínicos aumentados de tamaño. Esqueleto torácico sin lesiones traumáticas ni infiltrativas evidentes. En los cortes visibles de abdomen se aprecia aparente disminución del grosor del parénquima renal izquierdo y pequeños divertículos en colon descendente, sin signos de complicación.

Impresión diagnóstica:
Ateromatosis aortocoronaria y de troncos supraaórticos